TC de tórax

Hallazgos:
Árbol traqueo-bronquial principal permeable. Leve engrosamiento bronquial. Se identifican tres formaciones quísticas, de pared gruesa, la mayor de ellas de 10 mm, ubicada en el segmento apical del LSD. Nódulos de 5 mm en el segmento superior del LID y en el segmento basal lateral del LII. Superficies pleurales y pericardio sin alteraciones. Corazón de tamaño normal. Calcificaciones en el plano del anillo valvular aórtico. Grandes vasos mediastínicos de trayecto y calibre normales. No se observan linfonodos mediastínicos aumentados de tamaño. Esqueleto torácico sin lesiones traumáticas ni infiltrativas evidentes.

Impresión:
Quiste o nódulos pulmonares cavitados del LSD. El diagnóstico diferencial incluye lesiones neoplásicas primarias y secundarias. Nódulos (2) pulmonares en ambos lóbulos inferiores, indeterminados.